TC DE TÓRAX

HALLAZGOS:
Árbol tráqueo-bronquial principal permeable. Engrosamiento de la vía aérea y algunas bronquiolectasias en el segmento posterior del LSD, con retracción del parénquima adyacente. Extenso enfisema centrolobulillar y paraseptal difuso, asociado a algunas bulas apicales y bibasales, la mayor apical izquierda de 6.7 cm. No se observan imágenes de condensación. Pequeño nódulo calcificado apical derecho de aspecto benigno. Nódulo de 4 mm en segmento basal lateral del LID (im 131) y pequeños nódulos paracisurales derechos. Pleura y pericardio sin alteraciones. Corazón de tamaño normal. Grandes vasos mediastínicos de trayecto y calibre normal. Calcificaciones parietales aórticas. No se observa derrame pleural ni linfonodos mediastínicos aumentados de tamaño. Pequeña hernia hiatal por deslizamiento. Hernia diafragmática posterior derecha con contenido adiposo.

IMPRESIÓN:
Enfisema pulmonar buloso. Pequeños nódulos pulmonares derechos de naturaleza indeterminada. Bronquiolectasias aisladas en LSD. Ateromatosis cálcica de la aorta.